TC de tórax

Hallazgos:
Adecuada opacificación de la arteria pulmonar y sus ramas principales, no objetivando defectos de llene evidentes categóricos compatibles con tromboembolismo pulmonar. Tronco de la arteria pulmonar 28 mm. Aorta torácica de calibre normal. Corazón de tamaño normal, con adecuada relación de las cámaras ventriculares. Pericardio fino, sin derrame. No se observa derrame pleural. Vía aérea central principal permeable. Pulmones hipoinsuflados. Imágenes de condensación periféricas y peribronquiales bilaterales, algunas densidades en vidrio esmerilado y numerosas bandas pleuroparenquimatosas subpleurales mayores hacia el aspecto posterior de los campos pulmonares, asociadas a disminución del volumen pulmonar y leve distorsión de arquitectura bronquial. Adenopatías hiliares bilaterales y paraaórticas de hasta 13 y 14 mm respectivamente. Sin lesiones agresivas en esqueleto torácico. Vía venosa central derecha con extremo en vena cava superior. Sonda enteral con extremo distal en el fondo gástrico.

Impresión:
Estudio sin evidencia de tromboembolismo pulmonar. Control de neumonía covid 19, con predominio las imágenes de condensación y bandas pleuroparenquimatosas bilaterales asociadas a disminución de volumen y distorsión bronquial. Adenopatías hiliares y mediastínicas, de aspecto reactivo.